Hallazgos: Tráquea y bronquio derecho permeable, ocupación parcial de su lumen por material espumoso compatible con secreciones. El pulmón derecho presenta consolidación parcheada en los segmentos basales del lóbulo inferior que era evidente en estudio previo, de aspecto inflamatorio - infeccioso. Existe un espacio aéreo en el espesor de consolidación, que impresiona como un foco de enfisema. Enfisema pulmonar moderado que no ha variado. No observo neumotórax. Espacio postneumonectomía izquierdo ocupado por líquido, cuya cantidad no ha variado, no se observa burbujas de gas en dicha cavidad. No se evidencian adenopatías mediastínicas en este estudio no contrastado. Reservorio subcutáneo en pared torácica superior derecha con extremo distal del catéter en vena cava inferior.
Impresión diagnóstica: Impactación mucosa parcial en la tráquea y bronquio derecho, foco neumónico en lóbulo inferior derecho.